TC de tórax

Hallazgos:
Tráquea y bronquios principales permeables. No se identifican focos de condensación ni derrame pleural. Estabilidad de los pequeños nódulos pulmonares calcificados de predominio en el lóbulo inferior derecho. Persiste el aumento de atenuación en vidrio esmerilado y retículo en los lóbulos inferiores, sin cambios significativos al comparar con estudios previos. Corazón de tamaño normal. Pericardio sin alteraciones. Grandes vasos mediastínicos de calibre normales. Como variante anatómica se observa arteria subclavia derecha aberrante. Mínima ateromatosis cálcica aórtica. Linfonodos mediastínicos menores a 10 mm. Leve cambio degenerativos de columna dorsal.

Impresión diagnóstica:
Hallazgos sugerentes de enfermedad pulmonar intersticial inicial, sin signos de progresión. Pequeños nódulos calcificados de aspecto benigno, sin cambios. Mínimo enfisema pulmonar.